TC de tórax
Hallazgos: Examen técnicamente adecuado, con buena opacificación de la arteria pulmonar y sus ramas. No se observa defectos de llene endovasculares en el árbol arterial pulmonar compatibles con trombos. Tronco de la arteria pulmonar de 24 mm de diámetro. Relación VD/VI < 1, valores en rango normal. Restantes vasos mediastínicos sin alteraciones. Cámaras cardíacas de tamaño normal. No se observa derrame pericárdico. Adelgazamiento del septo interventricular en los tercio medio y apical, lo que puede ser secuelar isquémico. No se observa linfonodos mediastínicos aumentados de tamaño. Árbol traqueo-bronquial principal permeable. Parénquima pulmonar sin imágenes de condensación. Opacidades nodulares en vidrio esmerilado de distribución parcheada, peribroncovasculares y periféricas mayores a derecha, la de mayor tamaño en segmento posterior del LSD mide 8 mm (imagen 112). No se observa derrame pleural. Esqueleto torácico sin lesiones destructivas.
Impresión: Examen sin evidencias de tromboembolismo pulmonar. Opacidades nodulares en vidrio esmerilado bilaterales, pudieran ser de origen inflamatorio. Se sugiere controlar en 3 - 6 meses.